Tomografía computada de tórax

Hallazgos:
Vía aérea principal permeable. Tubo traqueal a 29 mm de la carina. Atelectasia de gran parte de los lóbulos inferiores. Ha aparecido un foco condensación que compromete los segmentos basales del lóbulo inferior derecho. Derrame pleural izquierdo moderado loculado, el lóculo de mayor tamaño superior ha aumentado de espesor de 40 a 44 mm, hay realce y engrosamiento difuso de las hojas pleurales a izquierda. No se observa neumotórax. Corazón y vasos del mediastino permeables. Prácticamente se ha resuelto el derrame pericárdico. Persiste colección líquida con componente hemático y realce periférico rodeando la aorta descendente, ha aumentado de espesor, p.ej. a la altura de la vena pulmonar inferior izquierda mide 12 mm versus 9 mm en examen previo, esta colección periaórtica está en íntimo contacto con la pleura mediastínica basal izquierda. Suave deformidad de la aorta en su pared lateral derecha a nivel supradiafragmático. Catéteres centrales sin cambios de posición. Solución de continuidad de los planos cutáneo y subcutáneo superficial en la región dorsolateral izquierda superior de la pared torácica, de aproximadamente 40 mm de largo por 15 mm de profundidad, no se evidencia compromiso de los planos profundos ni comunicación con espacio pleural. Escaso enfisema de partes blandas en relación a trayecto de tubo en el hipocondrio izquierdo. Resto del estudio sin cambios significativos.